TC de tórax
Hallazgos: Árbol traqueo-bronquial principal permeable, con marcado engrosamiento bronquial difuso y algunos fenómenos de impactación mucosa. No se demostro bronquiectasias. Opacidades parcheadas en vidrio esmerilado en ambos lóbulos superiores y lingula de distribución predominantemente periférica. Superficies pleurales y pericardio sin alteraciones. Corazón de tamaño normal. Grandes vasos mediastínicos de trayecto y calibre normales. Algunos linfonodos mediastínicos paratraqueales de hasta 8 mm de diámetro menor, no se identifican linfonodos mayores 10 mm. Esqueleto torácico sin lesiones traumáticas ni destructivas.
Impresión diagnóstica: Opacidades en vidrio esmerilado de lóbulos superiores, en el contexto sugerentes de neumonia viral, asociado a marcados cambios inflamatorios difusos de la vía aérea.